Descripción de hallazgos: Vía aérea principal permeable. Pulmones sin imágenes de condensación ni nódulos sospechosos. Corazón de tamaño normal. Pleuras y pericardio sin alteraciones. Grandes vasos mediastínicos de trayecto y calibre conservado. No se observa linfonodos aumentados de tamaño. Esqueleto torácico sin lesiones traumáticas ni destructivas. Reservorio de quimioterapia subcutáneo en la región pectoral izquierda, con extremo distal de su catéter en la aurícula derecha.
Impresión diagnóstica: Examen sin signos de diseminación torácica de primario conocido.